TC de tórax

Hallazgos:
Arbol traqueo bronquial principal permeable. Enfermedad pulmonar intersticial fibrosa con patrón consistente con UIP, sin cambios significativos en comparación con examen previo. Nódulo del segmento superior del LII sin cambios. No se observa derrame pleural ni neumotórax. Corazón y grandes vasos sin variaciones. No se observa derrame pericárdico. Pequeña hernia hiatal por deslizamiento. Dispositivo marcapaso con cables continuos con sus extremos distales ubicados en aurícula y ventrículo derecho.

Impresión:
Enfermedad pulmonar intersticial fibrosa, con patrón de UIP (neumonia intersticial usual), sin cambios significativos con respecto a examen previo. Nódulo pulmonar izquierdo estable. Pequeña hernia hiatal por deslizamiento. Ateromatosis cálcica aórtica.